TC de tórax

Hallazgos:
Aorta de calibre normal, sin imagen de disección de la íntima ni hematoma intramural. El árbol tráqueo bronquial principal se observa permeable. Insuflación pulmonar adecuada. No se observa foco de condensación, neumotórax ni derrame pleural. Cámaras cardiacas de tamaño normal. La arteria pulmonar se observa de calibre normal. No observo linfonodos mediastínicos aumentados de tamaño.

Impresión diagnóstica:
Examen sin evidencias de síndrome aórtico agudo.